Tomografía computada de tórax
Descripción de hallazgos: Aorta torácica de calibre y trayecto conservados en todos sus segmentos torácicos. Pequeñas placas ateromatosas hipodensas aórticas en arco y porción descendente, algunas de ellas calcificadas. No se identifican signos de trombosis, disección ni dilatación aneurismática. Placas de ateroma calcificado en arteria subclavia derecha e izquierda, sin determinar estenosis significativas. Arterias subclavias y axilares permeables. El tronco de la arteria pulmonar mide 22 mm. No se observan defectos de llene en tronco ni en ramas principales de arteria pulmonar. Corazón de tamaño normal. No se observan trombos intracavitarios. En tres cámaras la pared septal del VI mide 10,7 mm y su pared lateral 9,6 mm. Calcificaciones en vasos coronarios. Llama la atención la falta de representación con contraste del lumen de la CD, lo que puede estar en el contexto de una estenosis significativa o una oclusión a este nivel. Principales medidas de la aorta: Segmento Medida (mm) Anillo valvular aórtico 23 x 20 Porción sinusal 25 x 25 x 25 Unión sino-tubular 24 x 24 Aorta ascendente proximal 29 x 28 Istmo 22 x 23 Aorta descendente 20 x 22 Linfonodos mediastínicos de tamaño normal. Pericardio sin alteraciones. No se observa derrame pleural. Árbol traqueo-bronquial principal permeable. Pulmones adecuadamente insuflados, sin imágenes de condensación ni nódulos sospechosos. Esqueleto torácico sin lesiones destructivas ni infiltrativas.
Impresión diagnóstica: Sin hallazgos sugerentes de fuente embolígena en el tórax. Ateromatosis aortica y de vasos supraaórticos. Aterosclerosis coronaria. Signos sospechosos de suboclusión-oclusión de la arteria coronaria derecha, que se sugiere estudiar de forma dirigida si clínicamente se justifica.